TC de tórax

Descripción de hallazgos:
El tronco de la arteria pulmonar y sus ramas se observan de calibre normal. No se observa defectos de llene sugerentes de trombo. Foco de condensación en ambos lóbulos inferiores. No se observa derrame pleural. No se observa linfonodos mediastínicos aumentados de tamaño. Tubo endotraqueal en posición adecuada. Finas bandas atelectásicas en ambos lóbulos superiores. Cámaras cardiacas de tamaño normal. Relación ventrículo derecho - ventrículo izquierdo menor a uno.